TOMOGRAFÍA COMPUTADA DE TÓRAX

HALLAZGOS:
Árbol traqueo-bronquial principal permeable. Bronquiectasias quísticas en segmentos basales lateral y anterior de LID, pequeñas bronquiectasias cilíndricas en segmento lateral de LM, asociadas a disminución de volumen de dichos lóbulos. Bandas fibróticas en lóbulo LID. No se observa imágenes de condensación. No se observa nódulos mayores a 4 mm. Superficie pleural y mediastínica sin alteraciones. Grandes vasos mediastínicos de calibre y trayecto normales. Linfonodos mediastínicos de hasta 11 mm en la región subcarinal, parcialmente calcificados y linfonodos hiliares bilaterales de hasta 10 mm, también parcialmente calcificados. Mínima dilatación de arteria bronquial para el lóbulo inferior derecho hasta 3 mm, que emerge desde la aorta descendente. Espondilosis multisegmentaria incipiente. No se observa lesiones óseas infiltrativas. Secuelas traumáticas costales derechas.

IMPRESIÓN:
Bronquiectasias en LID y en menor medida, de LM. Adenopatías mediastínicas e hiliares, inespecífcas.